Tomografía computada de tórax
Hallazgos: Se logra adecuado contraste a nivel de arteria pulmonar y sus ramas segmentarias. No se identifican defectos de llene endoluminales compatibles con trombos. Arteria pulmonar de calibre normal, mide hasta 21 mm de diámetro maximo. La relación ventrículo derecho - ventrículo izquierdo es menor a 1 y no se observa desviación del tabique interventricular hacia la izquierda. Aorta torácica, troncos arteriales supra aorticos y arteria pulmonar de calibre normales y permeables. Corazón de tamaño normal, sin derrame pericardico. Árbol tráqueo-bronquial principal de calibre normal y permeable. Pulmones bien insuflados, sin condensación ni nódulos. Fina banda atelectásica basal izquierda. No hay derrame pleural ni neumotórax. No se observa linfonodos mediastínicos mayores a 10 mm. Incidentalmente se identifican dos lesiones hepáticas de 8 y 12 mm, hipodensas, en segmentos II y VII respectivamente.
Impresión: Examen negativo para tromboembolismo pulmonar actual. Lesiones hepáticas hipodensas que pudieran corresponder a quistes.